Tomografía computada de tórax
Hallazgos: Vía aérea principal permeable. No se observa focos de condensación. Nódulo pulmonar sólido de 4 mm en el segmento lateral del lóbulo medio. Nódulo subsólido de 6 mm en el segmento basal posterior del lóbulo inferior izquierdo (imagen 199). Tenue patrón de atenuación en mosaico pulmonar bilateral, que se acentúa discretamente en adquisición en espiración. No se observa derrame pleural. Corazón de tamaño normal. No se observa derrame pericárdico. Aumento de calibre de la aorta ascendente hasta 41 mm. Tronco arteria pulmonar de calibre normal. No se identifica adenopatías mediastínicas, hiliares ni axilares. Pequeña imagen hipodensa en lóbulo tiroideo derecho. Esqueleto torácico sin lesiones destructivas.
Impresión: Algunos signos de enfermedad inicial de la vía aérea pequeña. Pequeños nódulos pulmonares bilaterales, uno de ellos subsólido. Se sugiere controlar en 3 meses. Dilatación de aorta ascendente.